TC de tórax
Descripción de hallazgos: Similar tamaño de los abscesos pulmonares periféricos descritos en el lóbulo medio, sin embargo, ha disminuido significativamente su contenido líquido, el grosor y realce de su pared. Condensación persistente peribroncovascular con extensión hiliar del segmento superior del lóbulo inferior derecho, no presenta cambios, determina disminución de calibre de las estructuras broncovasculares que rodea, por lo que se debe considerar origen neoplásico. Nódulo de partes blandas hiliar izquierdo de aproximadamente 14 mm, ubicado entre las venas pulmonares, que no estaba presente en examen de ingreso y no han variado respecto a tomografía reciente, puede corresponder a una adenopatía. Persisten algunas densidades centrolobulillares periféricas asociadas a dilatación bronquiolar e impactaciones mucosas en el pulmón izquierdo, especialmente en el lóbulo superior, sin cambios significativos, salvo algunas del segmento basal posterior del lóbulo inferior que han disminuido de tamaño Leve derrame pleural derecho, de similar cuantía. Corazón y vasos del mediastino sin cambios. Leve dilatación de arterias bronquiales. Pequeña hernia hiatal por deslizamiento. Secuelas de fracturas costales anteriores derechas. Resto del examen no presenta cambios significativos.